INFORME DE TC DE TÓRAX
HALLAZGOS: Se obtiene contraste adecuado del tronco de la arteria pulmonar. El tronco de la arteria pulmonar se observa de calibre normal. No se observa defecto de llene sugerente de trombo. Placas calcificadas en las paredes aorticas. Enfisema pulmonar. Nódulo pulmonar de 4 mm en el segmento anterior del lobulo superior izquierdo. Nódulo pulmonar de 4 mm en el segmento anterior del lobulo superior derecho. Cámaras cardíacas de tamaño dentro de rangos normales, relación VD/VI. Nódulo tiroideo derecho calcificado, de 16 mm de diámetro.